Tomografía computada de tórax
Hallazgos: Adecuado contraste de arteria pulmonar y ramas principales. No se observan defectos de llene sugerentes de trombos. Tronco de la arteria pulmonar de calibre normal. Corazón de tamaño normal, con una relación VD-VI menor a 1. Aorta torácica permeable y de calibre conservado. Linfonodos mediastínicos de tamaño normal. Vía aérea principal permeable. No se observan focos de condensación. No se observa derrame pleural ni neumotórax.
Impresión: Examen sin evidencias de tromboembolismo pulmonar.